TOMOGRAFÍA COMPUTADA DE TÓRAX
HALLAZGOS: Examen técnicamente adecuado, con buena opacificación de la arteria pulmonar y sus ramas. No se observan defectos de llene en el árbol arterial pulmonar compatibles con trombos. Tronco de la arteria pulmonar de 25 mm de diámetro. Cámaras cardiacas de tamaño conservado, con relación VD/VI < 1. Grandes vasos mediastínicos sin alteraciones. No se observan linfonodos mediastínicos aumentados de tamaño. Superficies pleurales y pericardio sin alteraciones. Árbol traqueo-bronquial principal permeable. No se observan imágenes de condensación ni nódulos sospechosos. Nódulo pleural izquierdo, adyacente al lóbulo superior, homogénea, con densidad partes blandas, de bordes lisos, de 25 mm.
IMPRESIÓN: Examen sin evidencias de tromboembolismo pulmonar. Nódulo pleural izquierdo, que probablemente corresponde a un tumor fibroso pleural, sin cambios.